Informe de TC de tórax

Hallazgos:
Adecuado contraste de la arteria pulmonar y sus ramas. Dilatación y defectos de llene hipodensos en las ramas para los segmentos anterior del lóbulo superior derecho y basales anterior, medial y lateral del lóbulo inferior derecho, con extensión ramas subsegmentarias, compatibles con trombos. Tronco arterial pulmonar de calibre normal, aunque sus ramas están discretamente dilatadas en el origen. Corazón de tamaño aumentado de forma global, con relación VD/VI menor de 1. Calcificaciones coronarias. No se observa derrame pericárdico. Aorta torácica de calibre normal, con algunas placas de ateroma parcialmente calcificadas parietales. Linfonodos cervicales inferiores izquierdos, subaórticos, prevasculares, paratraqueales inferiores derechos, subcarinales e hiliares derechos aumentados de tamaño hasta 15 mm. Linfonodos axilares bilaterales de hasta 19 mm. Derrame pleural bilateral moderado, mayor a izquierda, con densidad de agua. Algunos engrosamientos pleurales nodulares bilaterales de baja densidad en los lóbulos superiores. Vía aérea principal permeable. Algunas secreciones en el bronquio fuente derecho. Atelectasia parcial de los lóbulos inferiores. Leve enfisema pulmonar de predominio paraseptal. Opacidad nodular peribroncovascular en vidrio esmerilado mal delimitada, que determina leve dilatación bronquiolar, en el segmento posterior del lóbulo superior derecho, de aproximadamente 26 mm. Nódulo pulmonar sólido de 8 mm en el segmento basal posterior del lóbulo inferior derecho (imagen 260). Esqueleto torácico sin lesiones destructivas.

Impresión:
Tromboembolismo pulmonar segmentario derecho de aspecto agudo, sin signos de sobrecarga ventricular derecha. Moderado derrame pleural bilateral. Engrosamientos pleurales bilaterales. Adenopatías mediastínicas y axilares bilaterales e hiliares derechas. Opacidad nodular focal del lóbulo superior derecho de naturaleza indeterminada, que se sugiere controlar en 3 meses. Nódulo pulmonar del lóbulo inferior derecho de naturaleza indeterminada. Leve enfisema pulmonar. Cardiomegalia. Ateromatosis aortocoronaria.